Hallazgos:
Vía aérea principal permeable. Nódulos pulmonares bilaterales sin cambios, el mayor sólido de 9 mm en el lóbulo inferior derecho. No se observa derrame pleural. Focos de engrosamiento pleural apicales. Grandes vasos del mediastino de aspecto conservado, permeables. Corazón de tamaño normal. Reservorio subcutáneo anterior izquierdo, con catéter con extremo en vena cava superior. Linfonodos mediastínicos de tamaño normal. Esqueleto sin lesiones destructivas.

Impresión:
Examen sin cambios respecto a estudios previos.